Hallazgos:
Árbol tráqueo-bronquial principal permeable. Engrosamiento de paredes de traquea y bronquios. Pulmones bien insuflados, sin imágenes de condensación. Atelectasia parcial en el LSI de aspecto cicatricial. Múltiples nódulos sólidos bilaterales, los mayores de 10, 9 y 8 mm en segmento anterior de LSD, en segmento medial del LM, en segmento basal medial del LII respectivamente. No se observa derrame pleural. Grandes vasos mediastínicos de trayecto y calibre normal. Trombosis de aspecto tumoral en vena cava inferior desde su unión con la aurícula. Defecto de llene compatible con trombo en rama segmentaria basal posterior del LID. Adenopatía subcarinal de 13 mm y retrocrurales. Corazón de tamaño normal. Fractura costal derecha consolidada.

Impresión diagnóstica:
Nódulos pulmonares bilaterales compatibles con metástasis. Signos de TEP segmentario basal derecho. Adenopatías retrocrurales y subcarinal.